TC DE TÓRAX
HALLAZGOS: Tráquea y bronquios principales permeables, de calibre conservado. Pulmones adecuadamente insuflados. En el segmento superior del lóbulo inferior derecho se observa opacidad triangular subpleural de 7 mm. de diámetro mayor. No se observan otros nódulos ni focos de condensación. Grandes vasos mediastínicos de calibre conservado. La arteria pulmonar mide 25 mm., la aorta ascendente 36 mm. y la descendente 30 mm. No se observa linfonodos mediastínicos, hiliares ni parietales aumentados de tamaño. Pleura y pericardio sin alteraciones. Corazón de tamaño normal. Estructura ósea sin alteraciones.
IMPRESIÓN DIAGNÓSTICA: Opacidad nodular de lóbulo inferior derecho de menor tamaño que en estudio previo, actualmente de aspecto benigno.